TC de tórax
Hallazgos: Árbol tráqueo-bronquial principal permeable. Grandes vasos mediastínicos de trayecto y calibre normal. Defecto de llene en arteria interlobar derecha, compatible con tromboembolismo pulmonar. Atelectasia y condensación del lobulo inferior izquierdo, del segmento basal lateral y basal posterior del lobulo inferior derecho. Tubo de drenaje ingresando al espacio pleural izquierdo, a través del quinto espacio intercostal, el cual rodeado por parenquima pulmonar. Derrame pleural bilateral, mayor a izquierda. No se observa linfonodos mediastínicos aumentados de tamaño. Corazón de tamaño normal.
Impresión diagnóstica: Tromboembolismo pulmonar de rama interlobar derecha. Derrame pleural bilateral, de mayor cuantía que en control previo. Tubo drenaje pleural izquierdo cuyo extremo distal impresiona estar en el espesor del parénquima pulmonar.